TC DE TÓRAX
DESCRIPCIÓN DE HALLAZGOS: Árbol traqueo bronquial principal permeable, con leve engrosamiento de las paredes bronquiales. Opacidades bilaterales en vidrio esmerilado, de distribución peribronquial y periférica, que comprometen el lóbulo superior derecho y los lóbulos inferiores, de predominio a izquierda, asociadas a algunos nódulos centrolobulillares mal definidos y pequeños focos de relleno alveolar. No se observan nódulos mayores de 4 mm. Superficies pleurales y pericardio sin alteraciones. Corazón de tamaño normal. Calcificaciones coronarias. Grandes vasos mediastínicos de trayecto y calibre normales. Calcificación en la pared aórtica, con predominio en la porción ascendente y menor compromiso del origen de arteria subclavia izquierda y segmento descendente. No se observan linfonodos mediastínicos aumentados de tamaño. No se observa lesiones óseas destructivas.
IMPRESIÓN DIAGNÓSTICA: Pequeños focos de relleno alveolar y signos de bronquiolitis bilateral, de posible origen inflamatorio-infeccioso. Ateromatosis aórtica y coronaria, con compromiso de aorta ascendente.